Tomografía computada de tórax

Antecedentes: Control COVID. Se compara con tomografía del 27-6-20 Hallazgos Árbol traqueo bronquial principal permeable. Áreas de tenue vidrio esmerilado de predominio periférico de similar distribución que en examen comparativo. No se observan focos de condensación ni nódulos sospechosos. Superficies pleurales y pericárdicas sin alteraciones Corazón de tamaño normal Grandes vasos mediastínicos de trayectos y calibres normales Ateromatosis en aorta descendente No se observan linfonodos hiliares ni mediastínicos aumentados de tamaño Espondilosis dorso lumbar. No se observan lesiones óseas destructivas. Esteatosis hepática difusa.

Impresión:
Disminución de las opacidades pulmonares bilaterales. Ateromatosis aórtica.